TOMOGRAFÍA COMPUTADA DE TÓRAX

HALLAZGOS:
Examen técnicamente adecuado, con buena opacificación de la arteria pulmonar y sus ramas. Defecto de llene oclusivo en la rama segmentaria posterior del LSD, y otro defecto de llene lineal no oclusivo en la rama segmentaria anterior del LSD, compatibles con trombos. Tronco de la arteria pulmonar de 23 mm de diámetro. Cámaras cardiacas de tamaño conservado, con relación VD/VI < 1. Leve derrame pericárdico. Ateromatosis de las arterias coronarias. Cambios postquirúrgicos de cirugía de revascularización coronaria, con suturas metálicas de esternotomía, clips quirúrgicos mediastínicos, dos tubos de drenaje mediastínicos anteriores, cables epipericárdicos y leve contenido aéreo y líquido laminar en el mediastino superior. Mínima ateromatosis cálcica aórtica. Dos catéteres venosos yugulares derechos y uno izquierdo, todos ellos con su extremo distal en la vena cava superior. Derrame pleural de moderada cuantía a derecha. Tubo de drenaje pleural izquierdo ingresando por el quinto espacio intercostal anterior Árbol traqueo-bronquial principal permeable. Tubo endotraqueal a 40 mm de la carina. Condensaciones atelectasicas que comprometen ambos lóbulos inferiores. Densidades lineales de aspecto cicatricial en el segmento apical del LSD, asociado a bronquiectasias por tracción y nódulo calcificado de 7 mm (imagen 36) y otro nódulo pulmonar de 3 mm en la periferia del LM (imagen 172). Sonda enteral con extremo distal en el cuerpo gástrico.

IMPRESIÓN DIAGNÓSTICA:
Tromboembolismo pulmonar segmentario anterior y posterior en el LSD. Moderado derrame pleural derecho. Cambios postquirúrgicos de cirugía de revascularización coronaria.